Informe de TC de tórax
Hallazgos: Árbol traqueo-bronquial principal permeable, con algunas secreciones en la tráquea inferior. Nódulo pulmonar solido espiculado con broncograma aéreo, que mide de 26 x 19 mm en el plano axial, localizado en el segmento lateral lóbulo medio (imagen 205), que determina retracción de la pleura del parénquima adyacente. Foco de condensación periférico del segmento posterior del lóbulo superior derecho, que contacta la superficie pleural, mide aproximadamente 29 mm. Múltiples nódulos pulmonares bilaterales de distribución aleatoria, de distintos tamaños, de hasta 13 mm, de predominio en lóbulos inferiores. Atelectasia parcial del segmento anterior del lóbulo superior derecho y del lóbulo medio. Enfisema centrolobulillar moderado a severo de predominio en lóbulos superiores. Derrame pleural laminar bilateral mayor a derecha. No se observa defectos de llene en el árbol arterial pulmonar compatibles con trombos. Tronco de la arteria pulmonar de 24 mm de diámetro. Cámaras cardiacas de tamaño conservado, con relación VD/VI < 1. Aumento de grosor de las paredes del VI hasta 15 mm. Dilatación de la aorta torácica descendente con diámetro máximo de 65 x 64 mm, a nivel del cuerpo vertebral de T8, con una placa de ateromatosis hipodensa parcialmente calcificada en su periferia, que presenta una pequeña ulceración caudal. Placas de ateroma parietales parcialmente calcificadas aórticas. Dilatación de la arteria bronquial derecha desde arco aórtico. La raíz aórtica impresiona de calibre normal. Adenopatías necróticas mediastínicas paratraqueales inferiores derechas y subcarinales de hasta 22 mm. Conglomerado de adenopatías hiliares derechas de similares características, que amputan la vena pulmonar superior derecha que determina estenosis de la arteria interlobar y, especialmente, de la rama para el lóbulo medio. Masa de partes blandas necrótica en la región cervical inferior y paratraqueal superior derecha, que corresponde a un conglomerado de adenopatías, rodea las arterias subclavia derecha y braquiocefálica del mismo lado y comprime el esófago proximal de las venas braquiocefálica derecha y cava superior, con dudoso trombo en su volumen, mide 53 x 39 mm en el plano axial. Lesión ósea lítica de aspecto agresivo del cuerpo vertebral de T9.
Impresión diagnóstica: Nódulo pulmonar del lóbulo medio de aspecto neoplásico. Foco condensación del lóbulo superior derecho, que puede ser inflamatorio o neoplásico Nódulos pulmonares bilaterales, compatibles con implantes secundarios. Adenopatías necróticas supraclaviculares, mediastínicas e hiliares derechas. Aneurisma de la aorta descendente. Enfisema pulmonar Lesión lítica vertebral de aspecto secundario. Hipertrofia ventricular izquierda.